TOMOGRAFÍA COMPUTADA DE TÓRAX

DESCRIPCIÓN DE HALLAZGOS:
Árbol tráqueo-bronquial principal permeable. Engrosamiento bronquial leve. Grandes vasos mediastínicos de trayecto y calibre normal. Placas de ateroma calcificadas en cayado aórtico, aorta descendente y mínimas en la raiz aórtica. Calcificaciones en arterias coronarias. Pulmones sin imágenes de condensación. Nódulo de 3 mm en lóbulo medio (imagen 53).. Banda atelectásica subsegmentaria en LID. Opacidad lineal irregular mal definida de 12 mm en segmento anterior del LSD. Enfisema pulmonar paraseptal leve en LSI. No se observa derrame pleural. No se observan linfonodos mediastínicos aumentados de tamaño. Corazón de tamaño límite superior. Mínimo derrame pericárdico.

IMPRESIÓN:
Enfisema pulmonar leve. Ateromatosis aórtica, troncos supraaórticos y coronarias.